Descripción de hallazgos: Vía aérea principal permeable, de calibre normal. Pulmones adecuadamente insuflados, no se observan focos de condensación. Eenfisema centrolobulillar aislado. Nódulo vidrio esmerilado de 6 mm en el segmento superior del lóbulo inferior izquierdo (imagen 128), ya descrito en examen previo. Opacidades en vidrio esmerilado en segmento basal anteromedial del lóbulo inferior izquierdo. Varias imágenes nodulares triangulares subpleurales de hasta 3 mm con aspecto de linfonodos. Superficies pleurales y pericardio sin alteraciones Corazón de tamaño normal. Grandes vasos mediastínicos de trayecto y calibre normales. No se observan linfonodos mediastínicos aumentados de tamaño. Esqueleto torácico sin lesiones traumáticas ni infiltrativas evidentes. Espondilosis dorsal media.
Impresión diagnóstica: Nódulo pulmonar sub sólido del LII, sin variación de tamaño respecto a estudio previo. Otras opacidades en vidrio esmerilado en el lóbulo inferior izquierdo de naturaleza indeterminada. Enfisema pulmonar aislado.